Tomografía computada de tórax
Hallazgos: Se ha instalado un drenaje pleural en el sector basal y posterior con su extremo distal en el seno costofrénico posterior. Ha disminuido en forma significativa el derrame pleural. El lóbulo inferior derecho se ha re-expandido, dejando en evidencia dos nódulos en el segmento basal anterior de 8 y 15 mm. de diámetros, los que no estaban presentes en TAC previo a su ingreso. Se observa también un foco de condensación nodular de aproximadamente 4 cm. de diámetro entre los segmentos basal lateral y basal posterior en la zona quirúrgica. En el espesor de esa condensación se observan corchetes metálicos. El bronquio del segmento basal medial del lóbulo inferior derecho se observa amputada prácticamente en su origen, terminando aparentemente en un fondo ciego. Nódulos calcificados de aspecto residual en ambos pulmones. Discreto aumento de tamaño de las cámaras cardíaca. Calcificaciones en arterias coronarias.